TC DE TÓRAX
HALLAZGOS: Árbol tráqueo-bronquial principal permeable. Grandes vasos mediastínicos de trayecto y calibre normal. Pulmones hipoinsuflados atelectasia pasiva del LII, y basal posterior del LID. Areas focales de árbol en brote en segmentos anterior y posterior de LSD. Nódulo calcificado de 4mm en segmento basal anterior de LII. Derrame pleural bilateral moderado, mayor a izquierda, con realce lineal de la hoja parietal a izquierda. Adenopatias infraclaviculares, paratraqueales, subcarinales y paraesofagicos aumentados de tamaño, que forman conglomerados con centro hipodenso, e impresionan comprimir esófago distal, con el cual no se reconoce plano de clivaje. Corazón de tamaño normal. Extensas calcificaciones coronarias.
IMPRESIÓN DIAGNÓSTICA: Adenopatías mediastinicas en conglomerados, comprimen esófago distal. Opacidades focales en lóbulo superior derecho que podría corresponder a proceso inflamatorio-infeccioso. Derrame pleural bilateral moderado, mayor a izquierda. Atelectasia lóbulo inferior izquierdo y segmento lingular. Ateromatosis coronaria.